TC de tórax

Hallazgos:
Árbol tráqueo-bronquial principal permeable. Grandes vasos mediastínicos de trayecto y calibre normal. Pulmones bien insuflados, sin imágenes de condensación ni nódulos. Finas bandas atelectásicas basales izquierdas. No se observa derrame pleural. No se observa linfonodos mediastínicos aumentados de tamaño. Persisten linfonodos paracardíacos, el mayor de 10 mm, sin cambios significativos respecto a examen previo. Corazón de tamaño normal.

Impresión diagnóstica:
Adenopatías paracardíacas, sin cambios significativos respecto a examen previo.